TOMOGRAFÍA COMPUTADA DE TÓRAX

HALLAZGOS:
Árbol tráqueo-bronquial principal permeable. Grandes vasos mediastínicos de trayecto y calibre normal. Tronco de arteria pulmonar mide 27 mm. Corazón de tamaño normal. Pulmones bien insuflados, sin imágenes de condensación. Nódulo sólido de 4 mm en segmento medial del lóbulo medio. No se observa derrame pleural. No se observa linfonodos mediastínicos aumentados de tamaño. Nódulo tiroideo izquierdo de 12mm.

IMPRESIÓN DIAGNÓSTICA:
Pequeño nódulo pulmonar de naturaleza indeterminada. Nódulo tiroideo izquierdo.